Tomografía computada de tórax
Descripción de hallazgos: Árbol traqueo-bronquial principal permeable. Pulmones adecuadamente insuflados, sin imágenes de condensación ni nódulos sospechosos. Superficies pleurales y pericardio sin alteraciones. Corazón de tamaño normal. Aorta torácica y arteria pulmonar de calibre conservado. No se observan linfonodos mediastínicos aumentados de tamaño. Linfonodo hiliar derecho levemente aumentado de tamaño, mide 11 mm. Esqueleto torácico sin lesiones destructivas o infiltrativas
Impresión diagnóstica: Linfonodo hiliar derecho levemente aumentada tamaño y que no estaba presente previamente.